Informe de TC de tórax
Hallazgos: Árbol traqueo-bronquial principal permeable. Tráquea con lesiones. Engrosamiento difuso de las paredes bronquiales. No se observa imágenes de condensación. Nódulo subpleural sólido del segmento apical del lóbulo superior derecho, espiculado, asociado a engrosamiento septal adyacente, mide 21 x 13 mm. Atelectasias subsegmentarias basales. Tenue patrón en mosaico, especialmente en lóbulo medio, sugerente de atrapamiento aéreo. Enfisema centro-lobulillar y paraseptal leve, con algunas bulas subpleurales de hasta 19 mm. Superficies pleurales y pericardio sin alteraciones. Leve derrame pleural bilateral, mayor a derecha. Corazón de tamaño conservado. Grandes vasos mediastínicos de trayecto y calibre normales. Ateromatosis parcialmente calcificada de la aorta, algunas de superficie irregular en la aorta descendente. Catéter venoso yugular derecho, con extremo distal en vena cava superior. No se observa linfonodos mediastínicos. Sonda enteral enhebrando el esófago con extremo distal intraabdominal. Cambios degenerativos de columna dorsal, no se observa lesiones traumáticas ni infiltrativas evidentes.
Impresión: Nódulo sólido de aspecto sospechoso en LSD. Leve derrame pleural bilateral, mayor a derecha. Enfisema pulmonar. Ateromatosis aórtica.